Tomografía computada de tórax
Antecedentes clínicos: Síndrome febril, inmunosupresión, síndrome meníngeo.
Hallazgos: Vía aérea principal permeable. Extenso compromiso nodular pulmonar centrolobulillar, principalmente en segmento posterior del lóbulo superior derecho, superior del lóbulo inferior derecho, lóbulo medio y segmentos basales del lóbulo inferior izquierdo, la mayoría de los nódulos se distribuyen con morfología de "árbol en brote" y los nódulos de mayor tamaño en el pulmón derecho se encuentran cavitados. No se observa derrame pleural significativo ni neumotórax. Grandes vasos mediastínicos permeables y de calibre conservado. Corazón de tamaño normal, sin derrame pericárdico. Linfonodos mediastínicos paratraqueales inferiores, subcarinales e hiliares bilaterales aumentados de tamaño especialmente a derecha hasta 12 mm. Esqueleto torácico sin lesiones infiltrativas.
Impresión diagnóstica: Signos de bronquiolitis infecciosa bilateral, que por sus características sugiere etiología tuberculosa. Adenopatías hiliares y mediastínicas.